HALLAZGOS: Vía aérea principal permeable. No se observan imágenes de condensación. Nódulos pulmonares bilaterales, algunos calcificados. Se observa aumento leve de tamaño de los nódulos ubicados en el segmento basal anterior del lóbulo inferior derecho, confluentes y que corresponden a lesiones secundarias de ubicación endobronquial. El nódulo mejor definido medía 9 mm y actualmente mide 10,5 mm. El resto de los nódulos no presenta cambios significativos respecto a examen previo. Enfisema pulmonar centrolobulillar y paraseptal, de predomino apical, sin cambios. No se observa derrame pleural. Corazón de tamaño normal. Calcificaciones coronarias. Pericardio sin alteraciones. Tronco de la arteria pulmonar aumentado de calibre, hasta 33 mm, sin cambios. Ateromatosis cálcica aórtica y de vasos supra aórticos. Adenopatía segmentaria inferior derecha de 13 mm. Pequeña hernia diafragmática posterior derecha, con contenido adiposo, sin cambios. Cambios degenerativos de la columna dorsal. Esqueleto torácico sin lesiones destructivas.
IMPRESIÓN: Aumento leve de tamaño de la lesión nodular y pequeños nódulos adyacentes del segmento anterior del lóbulo inferior derecho, de ubicación endobronquial. Adenopatía segmentaria en el LID. Enfisema pulmonar. Aumento de calibre del tronco de la arteria pulmonar. Ateromatosis aortica y coronaria.